TC de tórax

Descripción de hallazgos:
Examen técnicamente adecuado, con buena opacificación de la arteria pulmonar y sus ramas. No se observan defectos de llene en el árbol arterial pulmonar compatibles con trombos. Tronco de la arteria pulmonar de 23 mm de diámetro. Cámaras cardiacas de tamaño conservado, con relación VD/VI < 1. Grandes vasos mediastínicos sin alteraciones. No se observan linfonodos mediastínicos aumentados de tamaño. Prominentes linfonodos axilares bilaterales, con adenopatía axilar izquierda de 18 mm. No se observa derrame pleural. Pericardio sin alteraciones. Árbol traqueo-bronquial principal permeable. Opacidad nodular de relleno alveolar periférica de 10 mm en el lóbulo inferior izquierdo (imagen 88), y pequeño nódulo en vidrio esmerilado de 3 mm en el segmento apicoposterior del lóbulo superior izquierdo (imagen 87), ambas de aspecto indeterminado. Bandas atelectásicas bibasales. Esqueleto torácico sin lesiones traumáticas ni infiltrativas evidentes.

Impresión:
Examen sin evidencias de tromboembolismo pulmonar. Opacidad nodular periférica y pequeño nódulo en vidrio esmerilado en los lóbulos superior e inferior izquierdo respectivamente, de aspecto indeterminado.